Tomografía computada de tórax

Descripción de hallazgos:
Tubo traqueal bien posicionado. Pulmones poco insuflados, con opacidades con broncograma aéreo y disminución de volumen de los segmentos basales de ambos lóbulos inferiores, en estas condiciones ni identifico opacidades que sugieran enfermedad intersticial. Derrame pleural laminar. Aorta y arteria pulmonar de calibre normal. Corazón de tamaño normal. Sonda enteral por esófago torácico con extremo distal dirigido al abdomen. Vía venosa central derecha con extremo distal en vena cava superior. Pequeño foco de opacidades en vidrio esmerilado centro lobulillares agrupadas en el segmento anterior del lóbulo superior derecho.

Impresión diagnóstica:
Condensación y atelectasias basales en lóbulos inferiores. Pequeño foco posiblemente inflamatorio infeccioso en lóbulo superior derecho.